Tomografía computada de tórax

Hallazgos:
Tráquea y bronquios principales permeables. En el parénquima pulmonar se visualiza los siguientes nódulos: LOCALIZACION TAMAÑO (mm) Segmento anterior LSD 9 mm (antes 3 mm) Segmento anterior LSD 5 mm (antes 11 mm) Segmento posterior LSD no se visualiza (antes 3 mm) Segmento posterior LSD 7 mm (antes 9 mm) Segmento lateral del lóbulo medio no se visualiza (antes 8 mm) Segmento medial del lóbulo medio 1 mm (antes 2 mm) Segmento superior LID 2 mm (antes 2 mm). No se advierte nuevos nódulos pulmonares. En el mediastino no se observa adenopatías. Ateromatosis cálcica aorto coronaria. No se demostró lesiones óseas.

Impresión:
Control de neoplasia prostática, con múltiples nódulos pulmonares, uno de ellos (segmento anterior lóbulo superior derecho, imagen 53 serie N° 2) ha aumentado de tamaño, el resto ha disminuido de tamaño o permanecido estable.